TC de tórax

Hallazgos:
Árbol traqueo-bronquial principal permeable. Trazas de enfisema centrilobulillar de predominio en segmentos superiores. Han aumentado las opacidades reticulares y se han hecho evidentes focos de relleno alveolar y vidrio esmerilado periférico bilaterales, mayor en las regiones basales. En esta últimas zonas con un patrón perilobulillar. En la regiones inferiores han aumentado levemente los signos de fibrosis Nódulos pulmonares en el lóbulo superior derecho sin cambio de tamaño respecto estudio previo. Superficies pleurales y pericardio sin alteraciones. Corazón de tamaño normal. Cambios postquirúrgicos de cirugía de revascularización miocárdica, con calcificación de arterias coronarias. Grandes vasos mediastínicos de calibre y trayecto conservado. Ateromatosis del arco aórtico, aorta descendente y vasos supraaórticos. No se observan adenopatías mediastínicas. Esqueleto torácico sin lesiones traumáticas ni infiltrativas evidentes.

Impresión:
Signos de enfermedad pulmonar difusa con algunos elementos de fibrosis, con progresión respecto estudio previo. Las imágenes de relleno alveolar y vidrio esmerilado pueden corresponder a focos de neumonía organizada. Enfisema pulmonar. Ateromatosis aorta coronaria.